DESCRIPCIÓN DE HALLAZGOS: Persiste estenosis traqueal suglótica leve (aproximadamente 40%), sin variación respecto a examen previo. Restantes porciones del árbol traqueo-bronquial permeables, sin lesiones endoluminales. Signos de lobectomía superior izquierda (língula), con disminución de volumen de ese campo pulmonar y leve desviación hacia la izquierda de las estructuras mediastínicas. En torno al bronquio ántero-medial del LII persiste un nódulo de 4 mm, sin variaciones respecto a examen previo. Persisten los signos de enfermedad intersticial caracterizados por opacidades reticulares de distribución periférica, con áreas de cambios enfisematosos. Las opacidades periféricas nodulares del segmento superior del lóbulo inferior derecho han aumentado de tamaño, actualmente mide 24 mm (en examen previo medía 16 mm). Superficies pleurales y pericardio sin alteraciones. Corazón de tamaño normal. Grandes vasos mediastínicos de trayecto y calibre normales. Leve ateromatosis cálcica aórtica. Deformación de la arteria pulmonar izquierda secundaria a lobectomía. Linfonodos mediastínicos de tamaño conservado. Esqueleto torácico sin lesiones.
IMPRESIÓN: Control de ca. de pulmón con lobectomía superior izquierda. Opacidad focal periférica del LID de mayor tamaño. Considerar la posibilidad de lesión neoplásica. Nódulo pulmonar izquierdo, estable respecto a control previo. Enfermedad pulmonar intersticial, sin variaciones significativas respecto a examen previo. Estenosis traqueal subglótica, estable respecto a examen previo.